TC DE TÓRAX
HALLAZGOS: Tráquea y bronquios principales permeables. Focos de vidrio esmerilado de distribución peribroncovascular, de predominio periférico en el pulmón izquierdo, mayor en el lóbulo inferior, donde se acompañan de condensación periférica, se asocian a aisladas bronquiolectasias y a disminución de volumen del lóbulo inferior izquierdo. También hay algunas escasas opacidades en vidrio esmerilado peribroncovasculares en el lóbulo inferior derecho. Bandas atelectásicas bibasales. Nódulo sólido de 3 mm del segmento anterior del lóbulo superior derecho (imagen 128). Otros nódulos calcificados benignos bilaterales. Derrame pleural laminar izquierdo. Corazón de tamaño normal. Calcificaciones coronarias. Pericardio fino. Dilatación de la aorta ascendente, mide 41 mm. Calcificaciones parietales aórticas. Linfonodos de tamaño normal, algunos mediastínicos e hiliares izquierdos calcificados. Esqueleto tóracico sin lesiones traumáticas ni destructivas. Sonda enteral avanzada a estómago.
IMPRESIÓN: Pequeño nódulo del lóbulo superior derecho, de naturaleza indeterminada. Vidrio esmerilado en el pulmón izquierdo y lóbulo inferior derecho asociado a condensación basal izquierda, que pueden ser de origen inflamatorio - infeccioso. Derrame pleural laminar izquierdo. Dilatación de aorta ascendente. Ateromatosis aortocoronaria.